TOMOGRAFÍA COMPUTADA DE TÓRAX

HALLAZGOS:
Árbol traqueo-bronquial principal permeable. Engrosamiento difuso de la pared bronquial. No se observa imágenes de condensación. No se observa nódulos sospechosos. Aumento de las opacidades reticulares y en vidrio esmerilado bilaterales de distribución predominante subpleural y mayor hacia las bases, asociado a la presencia de bronquiectasias y bronquiolectasias por tracción y mayor panalización. Mínimo enfisema paraseptal. Superficies pleurales y pericardio sin alteraciones. Grandes vasos mediastínicos de calibre y trayecto conservados. Calcificaciones en arco aórtico y porción descendente de la aorta torácica y de vasos supraaórticos. Linfonodos mediastínicos de hasta 10 mm. Lesión osteolítica que determina aplastamiento vertebral de T6, que compromete el platillo superior, no presente en estudio previo. Nódulo hipodenso cortical renal derecho, posiblemente quiste.

IMPRESIÓN DIAGNÓSTICA:
Enfermedad pulmonar intersticial fibrótica, con patrón de neumonía intersticial usual (UIP), con significativa progresión respecto a estudio previo. Leve enfisema pulmonar. Ateromatosis aórtica y de vasos supraaórticos. Aplastamiento de T6.